TC de tórax

Antecedentes clínicos de post operatorio reciente. Requerimiento de oxígeno persistente. Obs TVP de clínica positivo. Hallazgos. Se explora dirigidamente el territorio de la arteria pulmonar con insuficiente opacificación. En estas condiciones se observan defectos hipodensos subsegmentarios basal lateral y posterior del lóbulo inferior derecho que pueden corresponder a tromboembolismo o artefactos de flujo. No se identifican defectos centrales. Arteria pulmonar de 32 mm. Hipoinsuflación con leve ascenso del hemidiafragma derecho. Engrosamiento traqueo bronquial bilateral. Tapones mucosos en bronquios subsegmentarios del lóbulo inferior derecho. Rellene bronquiolar distal en lóbulos superior e inferior derechos. Atelectasias subsegmentarias de segmentos basales mayor a derecha. No se identifican áreas de condensación. Bronquiectasias aisladas en lóbulo superior e inferior derechos. No se observa derrame pleural. Corazón de tamaño normal. Cavidades derechas no dilatadas. Calcificaciones en arterias coronarias. Aorta dada de calibre normal, con placas de ateroma parcialmente calcificadas. Elongación de tronco vasculares supraaórticos, con placas calcificadas no obstructivas. No se identifican adenopatías en mediastino. Paredes tórax sin lesiones. No se identifican lesiones óseas. También hernia de la columna dorsal.

Impresión diagnóstica:
Dudosos defectos de llene en arterias subsegmentarias del lóbulo inferior derecho que pueden corresponder a pequeño tromboembolismo o artefactos de flujo. Engrosamiento traqueo-bronquial, tapones mucosos y signos de bronquiolitis en evolución, mayor a derecha, probablemente inflamatorio-infeccioso. Ateromatosis aortocoronaria y de troncos vasculares supraaórticos. Leve dilatación de la arteria pulmonar.